Informe de TC de tórax

Descripción de hallazgos:
Se obtiene contraste adecuado de la arteria pulmonar y sus ramas. Defectos de llene en ramas segmentarias de todos los lóbulos, compatibles con trombos. Tronco de la arteria pulmonar de calibre dentro de rango normal (2,8 cm). Relación VD/VI menor a 1. Focos de condensación de base pleural en el LSD y ambos lóbulos inferiores, con caracteristicas compatibles con infarto o hemorragia secundaria al tromboembolismo. Derrame pleural derecho de leve cuantía.